Tomografía computada de tórax

Hallazgos:
Se logra adecuado contraste a nivel de arteria pulmonar y sus ramas segmentarias. No se identifican defectos de llenado endoluminales compatibles con trombos. Arteria pulmonar de calibre normal, mide hasta 31 mm de diámetro maximo. La relación ventrículo derecho - ventrículo izquierdo es menor a 1 y no se observa desviación del tabique interventricular hacia la izquierda.. Aorta toráxica, troncos arteriales supraaórticos, de calibre normal y permeable. Cardiomegalia. Prótesis valvular mitral in situ. Árbol tráqueo-bronquial principal de calibre normal y permeable. Atelectasia multisegmentaria del lóbulo inferior derecho y atelectasia pasiva en lóbulo inferior izquierdo. Nódulo calcificado de 6 mm en língula, de aspecto benigno. Derrame pleural bilateral de leve cuantía. No hay neumotórax . No se observa linfonodos mediastínicos mayores a 10 mm.

Impresión:
Examen negativo para tromboembolismo pulmonar actual. Atelectasia segmentaria lóbulo inferior derecho. Derrame pleural bilateral. Cardiomegalia.